Tomografía computada de tórax

Descripción de hallazgos:
Arbol traqueobronquial principal permeable. No se observan imágenes de condensación ni nódulos pulmonares. Persiste tenue patrón en mosaico basal. No se observa derrame pleural ni neumotórax. Grandes vasos mediastínicos sin cambios. Corazón de tamaño normal. No se observa derrame pericárdico. Persisten linfonodos paracardíacos de hasta 7 mm. Reservorio y catéter de quimioterapia subclavio izquierdo, con extremo distal en vena cava superior. Focos de esclerosis en cuerpo vertebral de T11 y cuerpo esternal, no visible en examen previo.

Impresión:
Tenue patrón en mosaico, sin cambios con respecto a examen previo. Adenopatías paracardíacas, sin cambios con respecto a examen previo. Lesiones escleróticas de columna y esternón de aspecto metastático.